HALLAZGOS: Tráquea y bronquios principales permeables. No se observan focos de condensación ni nódulos pulmonares sospechosos. Nódulo paracisural derecho poligonal de 3 mm, con aspecto de linfonodo intrapulmonar (imagen 175). Finas bandas atelectásicas bibasales. Se ha resuelto casi en su totalidad el derrame pleural derecho, actualmente laminar. Derrame pleural izquierdo sin cambios significativos, leve. En el espacio extrapleural posterolateral derecho a nivel del 8º espacio intercostal, se observa una imagen de morfología lenticular, que mide 38 x 7 mm, con densidad similar al medio contraste del territorio arterial sistémico, dependiente de pequeñas ramas aferentes de la arteria intercostal adyacente, que se encuentra dilatada hasta 3,5 mm y con eferente venosa intercostal que drena a la vena ácigos. Grandes vasos mediastínicos de trayecto y calibre habitual. Catéter venoso yugular derecho con extremo distal en aurícula derecha. Corazón de tamaño normal, sin derrame pericárdico. No se observan adenopatías mediastínicas o hiliares. Estructura ósea sin lesiones de aspecto agresivo.
IMPRESIÓN DIAGNÓSTICA: Derrame pleural derecho laminar y leve izquierdo. Malformación arteriovenosa extrapleural derecha, según lo descrito.